Tomografía computada de tórax
Descripción de hallazgos: Tráquea y bronquios fprincipales permeables Focos de condensación en segmentos posteriores de ambos lóbulos inferiores, asociado a engrosamiento bronquial y nódulos centrolobulillares y en árbol en brote, con otros de menor cuantía en la língula. Adenopatías paratraqueales derechas de hasta 10 mm de diámetro menor y aparentemente hiliares bilaterales. Leve enfisema paraseptal y centrolobulillar bilateral. No se observa derrame pleural ni neumotórax. Grandes vasos mediastínicos de trayecto y calibre conservados. Ateromatosis cálcica en aorta y troncos supraaórticos. Corazón de tamaño normal. Colelitiasis.
Impresión: Foco de condensación asociado a signos de bronquiolitis en ambos lóbulos inferiores. Adenopatías mediastínicas y aparentemente hiliares. Enfisema pulmonar leve. Ateromatosis aórtica y de troncos supraaórticos. Colelitiasis.